INFORME DE TC DE TÓRAX

HALLAZGOS:
Insuflación pulmonar adecuada. Pequeño nódulo calcificado en el segmento apicoposterior del lóbulo superior izquierdo de 2 mm de diámetro, sin variaciones. Variante anatómica en el lóbulo superior derecho (cisura accesoria de la vena ácigos). No se observa linfonodos mediastínicos aumentados de tamaño. Cámaras cardíacas de tamaño normal. No se observa derrame pleural.

IMPRESIÓN DIAGNÓSTICA:
Sin evidencias de extensión intratorácica de su enfermedad de base.